Informe de TC de tórax
Hallazgos: Árbol traqueo-bronquial principal permeable. Opacidades en vidrio esmerilado de predominio periférico y más acentuados hacia las bases, alguna de éstas condensantes. Bandas parenquimatosas subpleurales bibasales. Superficies pleurales y pericardio sin alteraciones. Corazón de tamaño normal. Grandes vasos mediastínicos de trayecto y calibre normal. No se observan linfonodos mediastínicos mayores a 10 mm. Esqueleto torácico sin lesiones traumáticas ni de aspecto agresivo.
Impresión: Hallazgos altamente sugerente de neumonía por COVID-19.